TOMOGRAFÍA COMPUTADA DE TÓRAX
HALLAZGOS: Árbol tráqueo-bronquial principal permeable. No se observan focos de condensación. Opacidades pulmonares lineales, con signos de disminución de volumen, de aspecto cicatricial en el LSI y segmento medial del LM, con bronquiolectasias cilíndricas en relación a ellas. No se observan nódulos pulmonares de aspecto sospechosos. Grandes vasos mediastínicos de calibre normales. Calcificaciones parietales del arco aórtico. Como variante anatómica se observa una arteria subclavia derecha aberrante. Superficies pleurales y pericardio sin alteraciones. No se observa derrame pleural. Linfonodos mediastínicos de tamaño normal, algunos calcificados. Corazón de tamaño normal. Esqueleto torácico sin lesiones traumáticas ni infiltrativas.
IMPRESIÓN: Cambios cicatriciales pulmonares bilaterales, según lo descrito.